INFORME DE TC DE TÓRAX

HALLAZGOS:
Árbol traqueo-bronquial principal permeable. Leve engrosamiento difuso de las paredes bronquiales. Pulmones sin imágenes de condensación. Nódulo sólido de 4 mm en el segmento lateral del lóbulo medio (imagen 146) y de 3 mm en el segmento basal posterior del LII (imagen 172). Superficies pleurales y pericardio sin alteraciones. Corazón de tamaño normal. Grandes vasos mediastínicos de trayecto y calibre normales. No se observan linfonodos mediastínicos aumentados de tamaño. Dos pequeñas imágenes líticas de 4 mm en cuerpo vertebral de T1 sin características de agresividad. Nódulo tiroideo derecho de 19 mm y otros dos pequeños nódulos hipodensos a izquierda.

IMPRESIÓN DIAGNÓSTICA:
Pequeños nódulos pulmonares de naturaleza indeterminada. Nódulos tiroideos.